TC de tórax

Hallazgos:
Adecuado contraste de la arteria pulmonar y sus ramas principales. No se observan defectos de llene sugerentes de trombos. El tronco de la arteria pulmonar mide 27 mm y la aorta ascendente mide 32 mm. Corazón de tamaño normal. La relación VD/VI es menor a 1. Calcificaciones en arterias coronarias. Restantes vasos mediastínicos de trayecto y calibre normales. Calcificaciones en pared aórtica y en troncos supraaórticos. Superficies pleurales y pericárdica sin alteraciones. No se observa derrame pleural. Vía aérea principal permeable. Marcada alteración del parénquima pulmonar, con fibrosis caracterizada por extenso panal de predominio basal y periférico, con escaso vidrio esmerilado, que ha aumentado levemente en segmento língular y lóbulo superior derecho. No se observa focos de condensación. Linfonodos mediastínicos menores de 10 mm. No se observan lesiones destructivas de esqueleto torácico.

Impresión:
Sin evidencias de tromboembolía pulmonar. Enfermedad pulmonar insterticial difusa fibrosa con patrón de UIP, con leve progresión. Ateromatosis aortocoronaria y de troncos supraaórticos.